Informe de TC de tórax

Descripción de hallazgos:
Examen limitado por artefacto de movimiento en hipoinsuflación. Tráquea y bronquios principales permeables. No se observan imágenes de condensación ni nódulos sospechosos. Opacidad en vidrio esmerilado hacia los segmentos posteriores de ambos campos pulmonares, mayor en bases y bandas atelectásicas, posiblemente por hipoinsuflación. Pequeñas calcificaciones hacia la periferia de la base del campo pulmonar derecho y algunas que impresionan pleurales. Leve dilatación de la aorta ascendente, que alcanza un calibre hasta 41 mm. Placas calcificadas aórticas, más prominentes en cayado y porción descendente. Placas calcificadas en vasos supraaórticos. Tronco arterial pulmonar mide un 26 mm. Pericardio sin alteraciones. No se identifica derrame pleural significativo. Corazón aumentado de tamaño. Extensas calcificaciones en vasos coronarios y en el plano valvular aórtico. Stent en CD. No identifico linfonodos mediastínicos aumentados de tamaño. Linfonodo cervical inferior izquierdo de 12 mm. Esqueleto torácico sin lesiones infiltrativas evidentes. En segmento visualizados del abdomen se observan cálculos en vesícula biliar,y lesiones renales izquierdas, que posiblemente correspondan a quistes.

Impresión:
Ateromatosis aortocoronaria y de vasos supraaórticos Leve dilatación de la aorta ascendente. Adenopatía cervical inferior izquierda. Colecistolitiasis.